Informe de TC de tórax
Hallazgos: Vía aérea principal permeable. Secreciones en el lumen de la tráquea proximal y pequeño traqueocele posterolateral derecho. No se observa focos de condensación ni nódulos pulmonares. Cambios de aspecto postquirúrgico pulmonares basales derechos. Grandes vasos mediastínicos permeables y de calibre normal. Corazón de tamaño normal, prótesis anular tricuspídea. Engrosamiento muscular apical y de la banda moderadora del VD, que no ha variado, en relación a lecho quirúrgico de neoplasia conocida. Infundíbulo del VD amplio. No se observa derrame ni nódulos pericárdicos, tampoco trombos intracavitarios. No se identificaron adenopatías. Engrosamiento nodular hiperdenso pleural a derecha, que no ha variado, compatible con cambios post pleurodesis. No se observa derrame pleural. Clips quirúrgicos en el mediastino prevascular y visceral. Alambres de esternotomía continuos. Sin lesiones óseas de carácter agresivo.
Impresión: Sin evidencias de recidiva o diseminación torácica.